INFORME DE TC DE TÓRAX
HALLAZGOS: Tráquea y bronquios principales permeables y de calibre conservado. Leve a moderado neumotórax derecho. En la cavidad pleural se observa un tubo ingresando por la región lateral con extremo en el ápice de este hemitórax. Condensación y disminución de volumen del lóbulo medio y el lóbulo inferior derecho. Condensación y disminución de volumen del lóbulo inferior izquierdo. Moderado derrame pleural bilateral sin signos de loculación en este estudio. Grandes vasos de calibre normal. Ateromatosis aórtica. Corazón de tamaño normal. No se observan linfonodos mediastínicos o hiliares aumentados de tamaño. Glándulas suprarrenales normales. Moderada ascitis.
IMPRESIÓN: Neumotórax derecho. Moderado derrame pleural bilateral. Condensación de ambos lóbulos inferiores y lóbulo medio asociado a disminución de volumen pulmonar. Ateromatosis aórtica. Moderada ascitis.